INFORME DE TC DE TÓRAX
HALLAZGOS: Arbol tráqueo bronquial principal permeable. No se observan focos de condensación pulmonar. Coartación de la aorta a nivel de istmo, en un segmento de 4 mm, asociada a abundante circulación colateral a través de arterias torácicas internas y principalmente del sistema posterior, cuyas ramas desembocan 1 cm distal al área de coartación (segmento que presenta ausencia de flujo de medio de contraste). Algunas colaterales torácicas internas derechas se introducen en el hígado. Corazón aumentado de tamaño, con calcificaciones del anillo valvular mitral y de arteria coronarias, hipertrofia ventricular izquierda (el septum mide alrededor de 1.8 cm.), relación ventrículo derecho/ventrículo izquierdo > 1, y crecimiento de aurícula izquierda con un defecto de llene a nivel de la orejuela. Tronco de la arteria pulmonar prominente. Mide 3.5 cm. de diámetro. Vena cava permeable.
IMPRESIÓN: Coartación aórtica con circulación arterial colateral. Ausencia de flujo en el segmento de la coartación (antecedente de tratamiento endovascular previo). Hipertensión pulmonar. Valvulopatía mitral y aumento de tamaño de la aurícula izquierda, con trombo en la orejuela. Cardiomegalia. Calcificación de arterias coronarias.